Tomografía computada de tórax

Hallazgos:
Árbol tráqueo-bronquial principal permeable. Pulmones bien insuflados, sin imágenes de condensación. Nódulo de 6 mm en segmento basal anterior del lóbulo inferior derecho. No se observa derrame pleural. Grandes vasos mediastínicos de trayecto y calibre normales. No se observa linfonodos mediastínicos aumentados de tamaño. Corazón de tamaño normal. No se observa derrame pericárdico.

Impresión:
Nódulo pulmonar derecho de naturaleza indeterminada, sin cambios respecto a examen previo.